TC de tórax
Hallazgos: Tráquea y bronquios principales permeables, con engrosamiento bilateral de las paredes bronquiales y fenómenos de impactación mucosa de la vía aérea distal. Disminución de calibre del bronquio lobar superior derecho y del bronquio intermedio. Bronquiectasias aisladas en lóbulo inferior derecho. Pérdida de volumen y bronquiectasias en el LM. Nódulo de 28 mm, de consistencia sólida, lobulado y de ubicación subpleural en el segmento basal anteromedial del LII. Extenso enfisema centrolobulillar y paraseptal bilateral predominantemente en los lóbulos superiores y en las regiones subpleurales, con presencia de bulas subpleurales de hasta 30 mm, especialmente en el LM. Finas opacidades reticulares subpleurales bibasales. Dos pequeñas opacidades nodulares en vidrio esmerilado de hasta 6 mm en LSI, inespecíficas. Aumento de la densidad del parénquima de los segmentos superior y basal posterior del LID. Superficies pleurales y pericardio sin alteraciones. Corazón de tamaño normal. Grandes vasos mediastínicos de calibre y trayecto normales, con placas calcificadas en el trayecto de la aorta, origen de los vasos supraaórticos y arterias coronarias. Origen común de la arteria carótida común y del tronco braquiocefálico derecho. Derrame pleural bilateral laminar a derecha y leve a izquierda. Calcificaciones de 12 mm en la región basal del pulmón izquierdo, inespecíficas. Linfoadenopatías cervicales inferiores, paratraqueales derechas e izquierdas, prevasculares, subaórticas, subcarinales, y la mayor de ellas, pre-vertebral de hasta 15 mm. Linfoadenopatía de 11 mm paracardíaca izquierda con calcificación algo excéntrica. No se observan lesiones óseas traumáticas ni destructivas evidentes en el esqueleto torácico.
Impresión: Nódulo pulmonar izquierdo de aspecto sospechoso. Atelectasia del LM. Extenso enfisema pulmonar. Derrame pleural bilateral mayor a izquierda. Adenopatías mediastínicas y cervicales inferiores bilaterales. Ateromatosis de la aorta, vasos supra-aórticos y arterias coronarias.